TC de tórax

Hallazgos:
Se obtuvo adecuada representación de tronco y ramas de la arteria pulmonar, que son de calibre normal. No se demostró imagen de tromboembolismo pulmonar. Aorta torácica escasamente opacificada, muestra calcificación parietal moderada del arco y segmento descendente, este último es tortuoso. Corazón de tamaño moderadamente aumentado, con dilatación de cavidades derechas. Marcapasos con extremo distal a la región apical del VD. Linfonodos mediastínicos inferiores a 10 mm. Derrame pleural laminar bilateral. Pericardio fino. Tráquea y bronquios centrales permeables, secreciones ocupando parcialmente la luz del bronquio izquierdo. Atelectasia parcial de ambos lóbulos inferiores. Moderado enfisema pulmonar homogéneo de distribución preferente centrolobulillar.

Impresión:
Examen negativo para tromboembolismo pulmonar. Moderado enfisema pulmonar. Ateromatosis aórtica y coronaria. Cardiomegalia. Atelectasia parcial de lóbulos inferiores, derrame pleural laminar.